Informe de TC de tórax

Hallazgos:
Vía aérea principal permeable. Pequeñas imágenes nodulares parietales traqueales, posiblemente secreciones. No se observan focos de condensación. Nódulo sólido de 3 mm paracisural en el segmento superior del lóbulo inferior derecho (imagen 54). Nódulo sólido de 6 mm en segmento basal posterior del lóbulo inferior izquierdo (imagen 85). Atelectasias subsegmentarias en lóbulos inferiores y lóbulo superior derecho. Principales troncos vasculares del mediastino de calibre y trayecto conservados. Corazón de tamaño normal. No se observan linfonodos mediastínicos aumentados de tamaño. No se observa derrame pleural. Esqueleto torácico sin evidencias de compromiso secundario. Hernia hiatal por deslizamiento.

Impresión diagnóstica:
Pequeños nódulos pulmonares bilaterales de naturaleza indeterminada. Atelectasias subsegmentarias bilaterales.